TC de tórax

Hallazgos:
Vía aérea principal permeable. No se observa focos de condensación. Tenue opacidad pulmonar focal de 5 mm en el segmento apical del lóbulo superior derecho (imagen 46). Pequeño nódulo completamente calcificado en el segmento basal anteromedial del lóbulo inferior izquierdo, benigno. Leve enfisema paraseptal y centrolobulillar bilateral. Opacidades reticulares bilaterales de predominio en lóbulos inferiores, de distribución periférica asociadas a tenue vidrio esmerilado y algunas bronquiolectasias por tracción, especialmente a izquierda. No se observa derrame pleural. Grandes vasos mediastínicos de calibre conservado. Corazón de tamaño normal. Linfonodos mediastínicos de tamaño normal. Escaso tejido tímico en mediastino anterior, sin nódulos. Pequeñas hernias diafragmáticas posteriores con contenido adiposo. Esqueleto torácico sin lesiones infiltrativas.

Impresión:
Enfisema pulmonar leve asociado a algunos cambios fibróticos pulmonares bilaterales. Opacidad nodular focal de lóbulo superior derecho de naturaleza indeterminada.